TC de tórax

Antecedentes: Enfisema. Elevado. Traquea y bronquios permeables, de calibre normal. Secreciones en el bronquio principal derecho. Signos de hiperinsuflación pulmonar. Enfisema de predominio centrolobulillar mayor en las regiones medias y superiores. No se observan focos de condensación ni nódulos sospechosos. Opacidad focal en vidrio esmerilado esmerilado de distribución peribronquial en el segmento basal anterior derecho del LID . Superficies pleurales normales, sin derrame. Grandes vasos del mediastino de trayecto y calibre conservado. Corazón de tamaño normal. No se observan adenopatías hiliares o mediastínicas. Pequeña hernia por deslizamiento. Quiste hepático. No se identifican lesiones óseas.

Impresión diagnóstica:
Moderado enfisema pulmonar. Opacidad focal en vidrio esmerilado en el LID, con mayor probabilidad de origen inflamatorio.